HALLAZGOS: Árbol traqueo bronquial principal permeable, no se demostró bronquiectasias. Múltiples focos mal delimitados de relleno alveolar y vidrio esmerilado, de distribución parcheada en ambos campos, con predominio periférico, no se demostró lesiones pulmonares cavitadas. Se asocia a opacidades centrolobulillares agrupadas en árbol en brote en ambos lóbulos superiores, a posterior. Mediastino muestra ganglios aumentados de tamaño en ubicación paratraqueal y subcarinal. Calcificaciones aórticas y coronarias, grandes vasos del mediastino y corazón de tamaño normales. No observo derrame pleural ni pericárdico.
IMPRESIÓN DIAGNÓSTICA: Patrón de relleno alveolar multifocal, como primera posibilidad plantea neumonía, dentro del diagnóstico diferencial vasculitis.